TC DE TÓRAX
HALLAZGOS: Tráquea y bronquios principales permeables. Parénquima pulmonar de volumen y arquitectura conservados, presenta numerosos focos de condensación parcheados bilaterales, los de mayor tamaño en lóbulo superior derecho, y algunos de morfología nodular en el campo pulmonar izquierdo. Asocia engrosamiento liso de los septos interlobulillares difuso. Escasas imágenes quísticas de paredes finas. Derrame pleural bilateral de leve cuantía. Corazón de tamaño aumentado, mínimo derrame pericárdico. Adenopatías mediastínicas paratraqueales y subcarinales. Leve calcificación de la válvula aórtica. En las imágenes de abdomen superior se observa ascitis, y cálculos en vesícula.
IMPRESIÓN DIAGNÓSTICA: Numerosos focos de relleno alveolar, plantea bronconeumonía como primera posibilidad diagnóstica, dada la presencia de focos nodulares a considerar infección por hongos. Derrame pleural bilateral. Adenopatías mediastínicas posiblemente reactivas. Ascitis. Cardiomegalia. Colelitiasis.